Tomografía computada de tórax
Hallazgos: Árbol tráqueo-bronquial principal permeable. Grandes vasos mediastínicos de trayecto y calibre normal. Aumento del tejido adiposo mediastinico (lipomatosis). Corazón de tamaño normal. Se observan imágenes en vidrio esmerilado difuso en lóbulo superior derecho y lóbulo inferior izquierdo, con formación de áreas psedunodulares. En segmento posterior del lóbulo superior derecho, lóbulo medio y lóbulo inferior derecho presentan relleno alveolar de predominio peribroncovascular y atelectasia principalmente del lóbulo inferior, asociado a engrosamiento de paredes bronquiales. No se observa derrame pleural. Adenopatía de 14 mm paratraqueal alta derecha. Catéter con borde inferior en vena cava superior. Sonda yeyunal. Aorta y arteria pulmonar de calibre normal, calcificaciones aortocoronarias. Los cortes abdominales muestran múltiple lesiones hipodensas en el hígado, que pueden corresponder a quistes.
Impresión: Infiltrados pulmonares de predominio en LSD, pueden estar en contexto de proceso inflamatorio-infeccioso. Atelectasia lóbulo inferior derecho. Adenopatía mediastínica.